TOMOGRAFÍA COMPUTADA DE TÓRAX

DESCRIPCIÓN DE HALLAZGOS:
Árbol traqueo bronquial principal permeable, con algunas secreciones en el bronquio principal derecho. Bronquiectasias cilíndricas en segmentos basales del lóbulo inferior derecho. Pulmones adecuadamente insuflados, no se observan imágenes de condensación. Pequeñas atelectasias lineales bi basales. Leve enfisema paraseptal de predominio en lóbulos superiores. No se observan nódulos sospechosos. Corazón de tamaño normal. Ateromatosis calcificada aórtica. Grandes vasos mediastínicos de trayecto y calibre conservado. No se observa linfonodos mediastínicos mayores de 10 mm de diámetro menor. Nódulo tiroideo derecho de 42 x 24 mm en sus ejes principales axiales. Esqueleto torácico sin lesiones traumáticas ni destructivas evidentes.

IMPRESIÓN DIAGNÓSTICA:
Estudio sin evidencias de diseminación de enfermedad de base en el tórax. Nódulo tiroideo derecho. Se sugiere estudio dirigido con ultrasonido. Ateromatosis coronaria calcificada. Bronquiectasias en lóbulo inferior derecho.